INFORME DE TC DE TÓRAX

HALLAZGOS:
Tráquea y bronquios principales permeables. En el parénquima pulmonar no se observan focos de condensación ni nódulos. No se observan signos de enfermedad pulmonar intersticial. Superficies pleurales normales. Grandes vasos de configuración y calibre normal. Corazón de tamaño conservado. Linfonodos mediastínicos de estructura y tamaño normal.

IMPRESIÓN:
Examen sin hallazgos significativos.